TC de tórax

Hallazgos:
Árbol tráqueo-bronquial principal permeable. Grandes vasos mediastínicos de trayecto y calibre normal. Pulmones bien insuflados, con focos de densidades centrolobulillares agrupadas en ambos lóbulos superiores e inferiores que se asocian a bronquiectasias cilíndricas y a focos de condensación intralobulillar en base pulmonar derecha y en língula, que podrían corresponder a bronquiolitis infecciosa como primera posibilidad, sin poder descartar impactación mucosa de la vía aérea pequeña. Nódulos de bordes bien definidos de 8mm en el segmento posterior del LSD, de 4mm adyacente a la cisura menor, de 2mm en el segmento superior del lóbulo inferior derecho, de 5mm en segmento superior de del lóbulo inferior izquierdo y de 4 mm en segmento basal anteromedial del LII, este último calcificado. Enfisema paraseptal aislado en lóbulo medio. No se observa derrame pleural. Engrosamiento parietal del esófago a nivel de la carina, asociado a 2 masas polipoideas unidad por un tallo, las que ocluyen parcialmente su lumen. Hernia hiatal con engrosamiento parietal asimétrico. Adenopatía paratraqueal izquierda inferior, subcarinales y paraesofágocas , sin un claro plano de clivaje con la pared esofágica. Adenopatía aorto pulmonar de 10 mm

Impresión diagnóstica:
Lesiones polipoideas y engrosamiento parietal esofágico de aspecto neoplásico, asociado a hernia hiatal. Opacidades pulmonares que podrían corresponder a bronquiolitis infecciosa como primera posibilidad. Nódulos pulmonares de naturaleza indeterminada. Adenopatias mediastínicas .